Hallazgos: Tubo de traqueostomía bien situado y permeable. Resto del árbol tráqueo-bronquial principal permeable. Vía venosa yugular derecha con extremo en vena cava superior. Vía venosa central con extremo en el tronco venoso braquiocefálico. Esófago con sonda naso enteral avanzada hasta el abdomen. Gran neumotórax izquierdo que determina colapso del pulmón ipsilateral y desplazamiento del mediastino hacia contralateral. Condensaciones con disminución de volumen en ambos lóbulos inferiores. Ascenso del hemidiafragma derecho. Grandes vasos mediastínicos de trayecto y calibre normal. No se observa derrame pleural. No se observa linfonodos mediastínicos aumentados de tamaño. Corazón de tamaño normal.
Impresión: Neumotórax izquierdo a tensión. Condensaciones en ambos lóbulos inferiores. Ascenso diafragmático derecho.